Informe de TC de tórax
Hallazgos: Árbol tráqueo-bronquial principal permeable. Engrosamiento nodular de la traquea en su región anterior que alcanza hasta la región proximal de los bronquios fuentes. Algunos de estos nódulos están calcificados. Pulmones bien insuflados, sin focos de condensación. Zona de menor atenuación del parénquima en el segmento superior del LID. Nódulo pulmonar de 2 mm en el segmento basal anterior derecho. Banda atelectasica subsegmentaria basal posterior izquierda. No se observa derrame pleural. No se observa linfonodos mediastínicos aumentados de tamaño. Corazón de tamaño normal, sin derrame pericárdico. Grandes vasos mediastínicos de trayecto y calibre normal.
Impresión: Signos de traqueobroncopatía osteocondroplástica. Pequeño nódulo pulmonar en lóbulo inferior derecho de naturaleza indeterminada.